Hallazgos: Árbol tráqueo-bronquial principal permeable. Grandes vasos mediastínicos de trayecto normal. Dilatación del tronco de la arteria pulmonar que alcanaza un diámetro de 32mm. Engrosamiento intersticial difuso bilateral de tipo reticular, con bronquiectasias por tracción, mayor en los lóbulos inferiores con extensas áreas de vidrio esmerilado y áreas parcheadas radiolúcidas, sugerentes de atrapamiento aéreo. No se observa derrame pleural. Adenopatías mediastínicas paratraqueales e hiliares bilaterales de hasta 18mm Corazón levemente aumentado de tamaño en forma global.
Impresión: Enfermedad intersticial pulmonar difusa con componente fibrótico, sin características típicas de UIP, su aspecto es sospechoso de una Neumonitis por Hipersensibilidad Crónica. Aumento de diámetro del tronco de la arteria pulmonar sugerente de hipertensión pulmonar. Cardiomegalia global leve.